Tomografía computada de tórax
Hallazgos: Árbol traqueo bronquial principal permeable. Extensas opacidades en vidrio esmerilado parcheadas, de distribución periférica y peribroncovascular, que comprometen todos los segmentos pulmonares, aproximadamente un 60-70% del volumen total. Se asocia a engrosamiento interlobulillar configurando un patrón en empedrado y a pequeños focos de condensación periféricos. Superficies pleurales y pericardio sin alteraciones. Corazón de tamaño normal. Grandes vasos mediastínicos de trayecto y calibre normales. Adenopatías subcarinales de hasta 13 mm. No se observan lesiones óseas traumáticas ni destructivas.
Impresión: Hallazgos altamente sugerentes de neumonía por COVID-19. Adenopatías mediastínicas de aspecto reactivo.